TC de tórax
Hallazgos: Se obtuvo buena representación del tronco y las ramas de la arteria pulmonar. No se observan defectos de llenado sugerentes de trombo. Calibre del tronco de la arteria pulmonar alcanza 2,41cm. La relación entre el diámetro del ventrículo derecho y el ventrículo izquierdo es menor a 1. No se observa derrame pericárdico ni derrame pleural. A nivel del parénquima pulmonar no observo focos de condensación. Pequeño nódulo de 3 mm en segmento superior de lóbulo inferior derecho, inespecífico. No se observa linfonodos mediastínicos mayores de 10 mm de diámetro.
Impresión: Examen negativo para TEP. Pequeño nódulo de 3 mm en segmento superior de lóbulo inferior derecho, inespecífico.